TC DE TÓRAX

HALLAZGOS:
Traquea y bronquios principales permeables y de calibre conservado. Enfisema pulmonar centro lobulillar y paraseptal. Tenues opacidades nodulares centro lobulillares en los lóbulos superiores. Nódulo de 5 mm. en el segmento basal anterior del lóbulo inferior derecho, sin cambios Nódulo no mayor de 3 mm. en el segmento apico posterior del lóbulo superior izquierdo, sin cambios. Nodulo de 8,9 mm en el segmento apicoposterior del lobulo superior izquierdo, adyacente al arco aortico, sin cambios. Nodulo de 6,4 mm en el lobulo medio, en la cisura menor, sin cambios. Nodulo de 3 mm en el segmento basal lateral del lobulo inferior izquierdo, sin cambios. Nodulo subpleural de 4 mm en el segmento basal anteromedial del lobulo inferior izquierdo, sin cambios. Nodulo subpleural de 4 mm en el segmento lingular inferior, sin cambios Nodulo de 5 mm en el segmento anterior del lobulo superior izquierdo, sin cambios. Grandes vasos de configuración y calibre conservado. Corazón de tamaño normal. No se observa linfonodos hiliares o mediastínicos aumentados de tamaño. Glándula tiroides sin alteración. Glándulas suprarrenales normales. Nodulo subcutáneo en la región pectoral derecho de 10 mm de diámetro (medía 6 mm en control previo).

IMPRESIÓN:
Nódulos pulmonares estables en relación a estudio previo. Nodulo subcutáneo pectoral derecho de leve mayor tamaño.